HALLAZGOS:
Vía aérea principal permeable. Bandas parenquimatosas retractiles en el segmento apical de lóbulo superior derecho, asociadas a una opacidad nodular alargada de 26 mm, engrosamiento pleural y densidades micronodulares, de aspecto secuelar. Opacidades en vidrio esmerilado en el segmento posterior del lóbulo superior derecho y en el lóbulo inferior derecho, peribroncovasculares. Nódulo de 5 mm en el segmento basal posterior de lóbulo inferior izquierdo, con halo en vidrio esmerilado (imagen 96). No se observa derrame pleural. Grandes vasos del mediastino permeables. Corazón de tamaño normal. Calcificaciones parietales aórticas. Reservorio subcutáneo pectoral izquierdo con catéter con extremo distal en vena innominada. Nódulo tiroideo derecho de 9 mm hipodenso. Linfonodos mediastínicos de tamaño normal. Signos de esófago - entero anastomosis. Esqueleto torácico sin lesiones destructivas.

IMPRESIÓN:
Nódulo pulmonar izquierdo de naturaleza indeterminada. Opacidades en vidrio esmerilado pulmonares derechas, que pueden ser de origen inflamatorio. Nódulo tiroideo derecho. Ateromatosis aórtica.